TC de tórax
Hallazgos: Vía aérea central permeable. Panalización y bronquiectasias por tracción periféricas extensas con gradiente apicobasal y discreto vidrio esmerilado, de similar extensión y severidad respecto a estudio previo. Nódulo sólido de 10 mm en el segmento basal lateral del lóbulo inferior derecho (imagen 278), sin cambios. No se observa derrame pleural. Pequeños nódulos calcificados bibasales de hasta 4 mm, benignos. No se observa derrame pleural ni pericárdico. Corazón de tamaño normal. Hipertrofia lipomatosa del septum interauricular, sin cambios. Tronco de la arteria pulmonar aumentado de calibre, mide 32 mm, sin cambios respecto a estudio previo. Placas ateromatosas calcificadas arco aórtico, aorta descendente y vasos coronarios. No se observa linfonodos mayores de 10 mm. Tampoco se identifican lesiones óseas infiltrativas. Calcificación densa tiroidea derecha. Hernia hiatal por deslizamiento. Nódulo de 39 mm con calcificaciones periféricas, que contacta el lóbulo hepático izquierdo, sin cambios. Otras pequeñas imágenes hipodensas en el lóbulo hepático izquierdo de aspecto quístico.
Impresión diagnóstica: Enfermedad pulmonar intersticial fibrosante con patrón compatible con neumonía intersticial usual (UIP), estable respecto a estudio previo. Hernia hiatal. Dilatación de la arteria pulmonar. Resto sin cambios.